TC de tórax

Antecedentes clínicos:
Tumor ovárico en estudio. No se cuenta con exámenes previos.

Hallazgos:
Vía aérea principal permeable. No se observa focos de condensación ni nódulos pulmonares sospechosos. Atelectasia parcial del segmento posterior del lóbulo superior derecho. No se observa derrame pleural. Superficie pleural lisa. Grandes vasos mediastínicos de calibre conservado. Corazón de tamaño normal. No se observa adenopatías mediastínicas ni hiliares. Esqueleto torácico sin lesiones traumáticas o infiltrativas.

Impresión:
Sin evidencias de diseminación secundaria.